Informe de TC de tórax
Hallazgos: Arbol tráqueo bronquial principal permeable. Nódulo de 2 mm. de diámetro en el segmento apical del lóbulo superior derecho. Nódulo de 2 mm. de diámetro en el segmento anterior del lóbulo superior izquierdo. Nódulo de 4 mm. de diámetro en el segmento basal antero-medial del lóbulo inferior izquierdo. Nódulo de 3.5 mm. de diámetro en el segmento basal posterior del lóbulo inferior derecho. Nódulo de 3 mm. de diámetro en el segmento lateral del lóbulo medio. Nódulo calcificado de 5 mm. de diámetro en el segmento anterior del lóbulo superior izquierdo. Imagen radiolúcida en el cuerpo vertebral D1 posiblemente hemangioma. Nódulos tiroídeos derecho, el mayor de aproximadamente de 2.3 cm. de diámetro en el lobulo derecho, de paredes calcificadas. Linfonodos axilares derechos aumentados de tamaño.
Impresión diagnóstica: Pequeños nódulos pulmonares de naturaleza indeterminada. Nódulo calcificados de aspecto benigno. Bocio multinodular.